Hallazgos:
Examen limitado por artefacto de movimiento respiratorio. Adecuado contraste de arteria pulmonar y ramas principales. Dilatación y defectos de llene sugerentes de trombos en ramas segmentarias basal lateral y basal posterior del lóbulo inferior derecho, lingular superior e inferior y segmentos basales lateral y anteromedial del lóbulo inferior izquierdo compatible con trombos. El tronco de la arteria pulmonar mide 28 mm. Corazón globalmente aumentado de tamaño, con una relación VD/VI menor a 1. Leve engrosamiento de las paredes del ventrículo izquierdo. Prótesis en anillo mitral. No se observa derrame pericárdico. Aorta torácica de calibre conservado, con algunas placas de ateroma parietales calcificadas, en troncos supraaórticos y arterias coronarias. Linfonodos mediastínicos de tamaño normal. Vía aérea central permeable. No se observan focos de condensación. Leve engrosamiento del intersticio axial bilateral y opacidades en vidrio esmerilado centrales bilaterales. Fenómenos atelectásicos en lóbulo medio y lóbulos inferiores. Imagen quística de 14 mm en el segmento anterior del lóbulo superior derecho. No se observa derrame pleural ni neumotórax. Alambres de cerclaje esternales continuos. Clips quirúrgicos en mediastino anterior. Imagen esclerótica en el aspecto lateral izquierdo del cuerpo vertebral T1, inespecífica.

Impresión:
Tromboembolismo pulmonar segmentario bilateral de aspecto agudo sin signos de sobrecarga ventricular derecha. Cardiomegalia. Leve hipertrofia y dilatación del ventrículo izquierdo. Algunos signos de edema intersticial pulmonar bilateral. Ateromatosis cálcica aórtica, de troncos supraaórticos y arterias coronarias.